INFORME DE TC DE TÓRAX

HALLAZGOS:
Tráquea y bronquios principales permeables, de calibre normal. Parénquima pulmonar de volumen y arquitectura conservados. No observo signos de enfermedad pulmonar intersticial. Superficies pleurales, y el pericardio no muestra alteraciones. Corazón y vasos mediastínicos de calibre y trayecto normal, no hay adenopatías mediastínicas. No observo nódulos pulmonares sospechosos. Nódulo pulmonar calcificado, benigno a nivel del seno costofrénico izquierdo.

IMPRESIÓN:
Sin hallazgos de significado patológico.